INFORME DE TC DE TÓRAX
HALLAZGOS: Presencia de múltiples nódulos y masas pulmonares sólidas con distribución aleatoria bilateral, algunas de ellas de mayor tamaño respecto del examen previo. Actualmente no se observa el nódulo mixto en el segmento apical del lóbulo superior izquierdo descrito en el examen previo. Focos de vidrio esmerilado parcheado distribuido en forma periférica y peribroncovascular en los segmentos lateral del lóbulo medio, superior del LID, lingular del LSI y superior del LII. Pequeño quiste pulmonar apical derecho. No se observa derrame pleural. Árbol traqueo bronquial principal permeable, con adelgazamiento a nivel del segmento distal de ambos bronquios principales, dado por la presencia de conglomerados adenopaticos mediastínicos e hiliares bilaterales, de leve menor tamaño respecto a examen previo, el de mayor tamaño de actualmente 9,2 x 5,1 cm en la región hiliar derecha y subcarinal. Cambios postquirúrgicos de la región cervical anterior baja. Presencia de tejidos con densidad de partes blandas en el mediastino anterior de 23 x 23 mm., de aspecto inespecífico. Grandes vasos mediastínicos impresionan de trayecto y calibre normal. Corazón de tamaño normal. Lesiones hipodensas mal definidas que comprometen el esternón y cuerpos vertebrales dorsales.
IMPRESIÓN: Nódulos pulmonares bilaterales, compatibles con implantes secundarios, algunos de ellos de mayor tamaño respecto de exámenes previos. Opacidad en vidrio esmerilado parcheadas bilaterales, que pudieran corresponder a fenómenos hemorrágicos y/o inflamatorios. Extensas adenopatía mediastínica hiliares bilaterales, asociado a disminución de calibre de la vía aérea, de leve menor tamaño respecto de exámenes previos. Lesiones del esqueleto torácico de aspecto secundario.